Informe de TC de tórax

Hallazgos:
Árbol traqueobronquial principal permeable. Opacidades en vidrio esmerilado, de distribución parcheada y predominio subpleural, en todo en lóbulos pulmonares, asociado a focos de condensación con algunos signos de organización en ambos lóbulos inferiores. No se observan nódulos sospechosos. No se identifica derrame pleural ni neumotórax. Corazón de tamaño normal, sin derrame pericárdico. Calcificaciones coronarias. Grandes vasos mediastínicos de calibre normal. El tronco de arteria pulmonar mide 26 mm. Ateromatosis cálcica del arco aórtico y aorta descendente. Adenopatía paratraqueal inferior de 11 mm, a nivel subaórtico e hiliar izquierdo, se identifican algunos linfonodos de hasta 9 mm. No se identifican lesiones óseas de aspecto agresivo.

Impresión:
Presencia de áreas en vidrio esmerilado periféricas y bilaterales, asociadas a focos de condensación en ambos lóbulos inferiores, con algunos signos de organización. Hallazgo altamente sospechoso de neumonía COVID 19. Ateromatosis aorta coronaria. Adenopatía paratraqueal inferior, inespecífica.